TC de tórax
Hallazgos: Examen técnicamente adecuado, con buena opacificación de la arteria pulmonar y sus ramas. No se observan defectos de llene en el árbol arterial pulmonar compatibles con trombos. Tronco de la arteria pulmonar de 22 mm de diámetro. Cámaras cardiacas de tamaño conservado, con relación VD/VI < 1. Leve derrame pericárdico. Grandes vasos mediastínicos sin alteraciones. No se observan linfonodos mediastínicos aumentados de tamaño. Moderado derrame pleural, mayor a izquierda, sin cambios. Atelectasia pasiva parcial del lóbulo inferior izquierdo de cambios. Resto del examen no muestra unos hallazgos de relevancia para consignar.
Impresión: Examen sin evidencias de tromboembolismo pulmonar. Moderado derrame pleural bilateral , de mayor cuantía a izquierda sin cambios. Minimo derrame pericárdico.